Informe de TC de tórax
Hallazgos: Se observa numerosos focos parchados de atenuación en vidrio esmerilado , comprometiendo todos los lóbulos del pulmón derecho y el lóbulo inferior izquierdo. El árbol bronquial se observa permeable. No se observa lesiones endobronquiales. Estructuras vasculares mediastínicas sin alteraciones. Linfonodos mediastínidos paratraqueales discretamente aumentados de tamaño. Cámaras cardíacas discretamente aumentadas de tamaño. Derrame pericárdico laminar.
Impresión: Los hallazgos descritos son inespecíficos, sin embargo en el contexto de un paciente con hemoptisis son compatibles con focos de hemorragia alveolar.